Informe de TC de tórax
Hallazgos: Examen limitado por artefacto de movimiento respiratorio. Árbol traqueo bronquial principal permeable. Moderado engrosamiento difuso de las paredes bronquiales más evidente en lóbulos inferiores. Moderado enfisema centrolobulillar y paraseptal, de predominio en lóbulos superiores. Superficies pleurales y pericardio sin alteraciones. Corazón de tamaño normal. Grandes vasos mediastínicos de trayecto y calibre normales. Ateromatosis calcificada en aorta, troncos supraaórticos y arterias coronarias. No se observan linfonodos mediastínicos aumentados de tamaño. Esqueleto torácico sin lesiones traumáticas ni destructivas. Imagen de abdomen superior se observa lesiones redondas de baja densidad la corteza renal izquierda, que pudieran corresponder a quistes.
Impresión: Moderado enfisema pulmonar. Cambios de aspecto inflamatorio difuso de la vía aérea. Ateromatosis aortocoronaria. Lesiones renales izquierda que puede corresponder a quistes, que sugiere valoración dirigida p.ej. con ultrasonido.